TOMOGRAFÍA COMPUTADA DE TÓRAX
HALLAZGOS: Pulmones hipoinsuflados. Tráquea y bronquios permeables. Importante derrame pleural derecho y leve a moderado a izquierda. No se observan engrosamientos nodulares, masas pleural o pulmonares. Condensación y atelectasia del lóbulo inferior derecho y en menor magnitud a izquierda,asociado al derrame. Grandes vasos de trayecto normal. Aumento de calibre del tronco de la arteria pulmonar mide 34 mm. Corazón aumentado de tamaño. Leve derrame pericárdico. Linfonodos mediastínicos aumentados levemente de tamaño, de hasta 12 mm de diámatro menor. También se observan algunos linfonodos axilares izquierdos aumentados de tamaño. Bocio difuso, como hallazgo incidental. No se identifican lesiones óseas destructivas.
IMPRESIÓN DIAGNÓSTICA: Derrame pleural bilateral mayor a derecha. Condensación y atelectasia en los lóbulos inferiores asociado al derrame. Cardiomegalia. Aumento de calibre del tronco de la arteria pulmonar. Adenopatías mediastínicas.